Informe de TC de tórax

Hallazgos:
Árbol traqueo-bronquial principal permeable. Pulmones sin imágenes de condensación. Nódulo pulmonar de 4 mm en el segmento anterior del LSD aplanado (imagen 63). No se observa derrame pleural ni neumotórax. Corazón de tamaño normal. Escasas calcificaciones coronarias. No se identifica derrame pericárdico. Grandes vasos mediastínicos de trayecto y calibre normales. Ateromatosis parcialmente calcificada aórtica y de vasos supraaórticos. No se identifica adenopatías hiliares ni mediastínicas. Cambios degenerativos de la columna dorsal multisegmentarios. Pequeñas hernias diafragmáticas posteriores con conteniendo adiposo.

Impresión:
Nódulo pulmonar derecho, inespecífico. Ateromatosis aórtica y coronaria.